TC DE TÓRAX

HALLAZGOS:
Vía aérea principal permeable. No se observan imágenes de condensación. Opacidades reticulares pulmonares periféricas bilaterales de predominio basal, asociadas a pequeños focos de panalización en los lóbulos inferiores y algunos quistes subpleurales. No se observa derrame pleural ni neumotórax. Grandes vasos mediastínicos de trayecto y calibre conservados, con placas de ateroma parietales calcificadas en troncos supraaórticos y aorta, las que se distribuyen predominantemente a nivel del arco. Corazón aumentado de tamaño. Calcificaciones en arterias coronarias. Linfonodos mediastínicos de hasta 11 mm a nivel subcarinal.

IMPRESIÓN DIAGNÓSTICA:
Compromiso pulmonar insterticial, con elementos de fibrosis. Ateromatosis cálcica aórtica, de troncos supraaórticos y de arterias coronarias. Cardiomegalia.